Hallazgos: Árbol traqueo-bronquial principal permeable. Pulmones sin imágenes de condensación. Ha aparecido un nódulo sólido de 4 mm en el LSI (imagen 89). Moderado derrame pleural bilateral. Atelectasias pasivas bilaterales secundarias. Pericardio sin alteraciones. Corazón aumentado de tamaño a expensas de aurícula izquierda. Calcificaciones en el plano de la válvula mitral. Grandes vasos mediastínicos de trayecto y calibre normales. Placas ateromatosas calcificadas aorticas, supraaórticas, válvula aórtica y coronarias. No se observan linfonodos mediastínicos aumentados de tamaño. Esqueleto torácico sin lesiones. Cambios degenerativos multisegmentarios.
Impresión: Moderado derrame pleural bilateral. Pequeño nódulo pulmonar izquierdo de naturaleza indeterminada. Prótesis aórtica y coronaria. Calcificaciones en el plano valvular aórtico y mitral. Crecimiento de aurícula izquierda.